Descripción de hallazgos:
Árbol traqueo-bronquial principal permeable. Persisten sin cambios los nódulos adosados a vasos de 4 mm en la língula (imagen 201) y en el segmento superior del lóbulo inferior izquierdo (imagen 198). No han aparecido nuevos nódulos. Imágenes aisladas de enfisema centrolobulillar, sin cambios. Superficies pleurales y pericardio sin alteraciones. Corazón de tamaño normal. Grandes vasos mediastínicos de calibre y trayecto normales. No se observan adenopatías mediastínicas. Esqueleto torácico sin lesiones traumáticas ni infiltrativas evidentes. Reservorio subcutáneo de quimioterapia pectoral derecho con catéter con extremo en vena cava superior.

Impresión diagnóstica:
Nódulos pulmonares izquierdos con aspecto de linfonodos intrapulmonares, sin cambios respecto a examen previo.